Tomografía computada de tórax
Hallazgos: Artefacto por movimiento respiratorio. Adecuado contraste de la arteria pulmonar y sus ramas. No se observa defectos de llene sugerentes de trombos. Tronco arterial pulmonar de calibre normal. Corazón de tamaño conservado, no se observa derrame pericárdico. Pequeñas calcificaciones en arterias coronarias. Aorta de calibre normal, con placas de ateroma calcificadas parietales, así como en los troncos supraaórticos. Pequeña hernia hiatal por deslizamiento. No se observa linfonodos mayores de 10 mm. No se identifica derrame pleural. Vía aérea principal permeable. No se observa focos de condensación. Opacidades reticulares y en vidrio esmerilado pulmonares bilaterales de distribución parcheada, de predominio peribroncovascular y en lóbulos superiores. No se observa panal. No se identifica nódulos pulmonares sospechosos. Alteración difusa de la densidad ósea, especialmente en el esqueleto axial, con imágenes osteolíticas y osteoblásticas. Leve acuñamiento de la plataforma superior del cuerpo vertebral L1.
Impresión: Sin evidencias de tromboembolismo pulmonar. Ateromatosis aortocoronaria. Enfermedad pulmonar difusa con elementos de fibrosis, con patrón incompatible con UIP. Alteración difusa de la densidad ósea, según lo descrito, de aspecto neoplásico.